TC de tórax
Hallazgos: Examen técnicamente adecuado, con buena opacificación de la arteria pulmonar y sus ramas. No se observan defectos de lleno en el árbol arterial pulmonar compatibles con trombos. Tronco de arteria pulmonar de 24 mm de diámetro. Cámaras cardíacas de tamaño conservado, con relación VD/VI menor a 1. Grandes vasos mediastínicos sin alteraciones. No identifico adenopatías mediastínicas. Árbol traqueo-bronquial principal permeable. Extensas opacidades en vidrio esmerilado y condensaciones difusas bilaterales, en todos los lóbulos pulmonares, de predominio en los segmentos posteriores. Superficies pleurales y pericardio sin alteraciones. Esqueleto torácico sin lesiones traumáticas ni destructivas.
Impresión: Examen sin evidencias de tromboembolismo pulmonar. Hallazgos compatibles con neumonía COVID 19.